Informe de TC de tórax

Descripción de hallazgos:
Árbol traqueo-bronquial principal permeable. Opacidades reticulares periféricas bilaterales de predominio basal, asociadas a bronquiectasias y bronquiolectasias por tracción, con incipiente panalización en el aspecto posterior del lóbulo inferior derecho. Las alteraciones descritas presentan un patrón de distribución heterogénea. No se observa imágenes de condensación, nódulos sospechosos ni atrapamiento aéreo. Superficies pleurales y pericardio sin alteraciones. Corazón impresiona de tamaño normal. Calcificaciones coronarias. Grandes vasos mediastínicos de trayecto normal. Tronco de la arteria pulmonar mide 34 mm de diámetro. Linfonodos mediastínicos bilaterales, cervicales inferiores e hiliares derechos aumentados de tamaño hasta 17 mm en el eje menor. Pequeña hernia hiatal por deslizamiento. Esqueleto óseo visible sin lesiones destructivas. Pequeña secuela traumática del arco anterior de la tercera costilla derecha. Costilla cervical izquierda, como variante anatómica. Quiste simple renal izquierdo de aproximadamente 24 mm de diámetro.

Impresión:
Enfermedad pulmonar intersticial difusa, con signos de fibrosis, compatible con patrón UIP. Aumento de calibre del tronco de la arteria pulmonar. Adenopatías hiliares y mediastínicas, inespecíficas. Ateromatosis coronaria. Pequeña hernia hiatal.